Hallazgos:
Examen técnicamente adecuado, con buena opacificación de la arteria pulmonar y sus ramas. No se observan defectos de lleno en el árbol arterial pulmonar compatibles con trombos. Tronco de arteria pulmonar de 27 mm de diámetro. Cardiomegalia a expensas de cavidades izquierdas, con relación VD/VI menor a 1. Grandes vasos mediastínicos sin alteraciones. Ateromatosis calcificada de los vasos supraaórticos, arco aórtico y aorta descendente. Múltiples adenopatías paraaórticas, subaórticas, paratraqueales bilaterales y retrocrural de hasta 19 mm en el eje menor. Tráquea y árbol bronquial derecho permeables. Gran masa sólida pulmonar parahiliar izquierda, de aspecto neoplásico, que mide 26 x 42 x 48 mm en sus ejes transverso, anteroposterior y longitudinal respectivamente. Dicha masa comprime y estenosa parcialmente la rama de la arteria pulmonar para el lóbulo inferior izquierdo y el bronquio principal izquierdo observándose permeable hacia distal. Se observan además incontables lesiones focales nodulares en todos los lóbulos pulmonares, que impresionan como diseminación secundaria. Condensaciones - atelectasias en ambas bases pulmonares. Superficies pleurales y pericardio sin alteraciones. Múltiples lesiones osteolíticas en el cuerpo del esternón, escápula derecha, y lesiones de aspecto infiltrativo en algunas costillas.

Impresión:
Examen sin evidencias de tromboembolismo pulmonar. Condensaciones - atelectasias en ambas bases pulmonares, de aspecto atípico para neumonía por Covid. Masa pulmonar parahiliar izquierda de aspecto neoplásico con múltiples lesiones satélites intraparenquimatosas sugerentes de diseminación secundaria. Múltiples adenopatías mediastínicas y lesiones osteolíticas compatibles con diseminación secundaria. Ateromatosis aórtica y de vasos supraaórticos.